Tomografía computada de tórax

Descripción de hallazgos:
Árbol traqueo-bronquial principal permeable. Escasa cantidad de secreciones traqueales. Tubo traqueal con extremo distal a 18 mm de la carina. Tenues opacidades en vidrio esmerilado de distribución periférica que comprometen principalmente ambos lóbulos superiores y lóbulo inferior derecho, se asocian a escasas bandas subpleurales en la periferia de ambos lóbulos inferiores. El compromiso es menor a 10% del parénquima pulmonar. No se observan focos de condensación. Atelectasias subsegmentarias bibasales. Mínimo derrame pleural bilateral. Corazón de tamaño normal, sin derrame pericárdico. El tronco de la arteria pulmonar mide 37 mm. El resto de los grandes vasos mediastínicos son de trayecto y calibre normal. Ateromatosis calcificada aórtica y de vasos supraaórticos. Catéter venoso de inserción periférica derecho con extremo distal en aurícula derecha. No se observan linfonodos mediastínicos aumentados de tamaño. Escasas burbujas de aire en las partes blandas de la pared torácica anterosuperior. Estructura ósea sin lesiones de aspecto agresivo. Desviación escoliótica de la columna dorso lumbar de convexidad derecha, moderados cambios degenerativos cérvico-dorso-lumbares y anterolistesis grado 1 de T1 sobre T2. Cirrosis hepática asociada a esplenomegalia y ascitis leve - moderada. Colecistolitiasis.

Impresión diagnóstica:
Tenues opacidades en vidrio esmerilado periféricas, que pueden estar en contexto de COVID 19, con compromiso < 10% del parénquima pulmonar. Mínimo derrame pleural bilateral. Dilatación del tronco de la arteria pulmonar. Ateromatosis aórtica y de vasos supraaórticos. Cirrosis hepática asociada a esplenomegalia y ascitis leve - moderada. Colecistolitiasis.